Descripción de hallazgos: Vía aérea principal permeable. Emergencia precoz del bronquio apical del lóbulo superior derecho. No se observa focos de condensación ni nódulos pulmonares. No se observa derrame pleural. Grandes vasos mediastínicos permeables y de calibre normal. Placas de ateroma hipodensas en aorta descendente. Reservorio subcutáneo pectoral derecho con extremo de catéter en vena cava superior. Corazón de tamaño normal, no se observa derrame pericárdico. Linfonodos mediastínicos normales. Acuñamiento vertebral dorsal medio, descrito en estudios previos y sin cambios. No se observa lesiones óseas infiltrativas.
Impresión diagnóstica: Sin evidencia de diseminación secundaria y sin cambios.